TC de tórax

Descripción de hallazgos:
Vía aérea principal permeable. Opacidades en vidrio esmerilado multifocales de distribución peribroncovascular y periférica en los lóbulos superiores, con algunos septos interlobulillares engrosados, constituyendo un patrón "en empedrado". Masa pulmonar del lóbulo inferior derecho de 43 x 36 mm, de bordes irregulares y espiculados, en contacto con la superficie diafragmática. Engrosamiento septal y del intersticio axial bilateral, de predominio a derecha, más acentuado en el lóbulo inferior. Nódulo de 10 mm en el segmento basal posterior del LII (im 215). Superficies pleurales lisas. Derrame pleural bilateral leve, mayor a derecha. Corazón aumentado de tamaño. Calcificaciones coronarias. Tenues calcificaciones de la válvula aórtica y mitral. La aorta ascendente mide 39 mm. Calcificaciones parietales aórticas. Dilatación del tronco de la arteria pulmonar, mide 34 mm de diámetro transverso. Múltiples adenopatías cervicales inferiores, hiliares y mediastínicas de hasta 23 mm. No se identifica lesión ósea traumática ni destructiva en el esqueleto torácico. Lesión hipodensa de 17 mm en el segmento VII del hígado.

Impresión:
Masa pulmonar basal derecha que puede ser de origen neoplásico. Adenopatías mediastínicas, hiliares y cervicales inferiores. Nódulo pulmonar basal izquierdo, de naturaleza indeterminada. Signos de edema pulmonar. Opacidades en vidrio esmerilado lóbulos superiores, inespecíficas, pueden estar en contexto de edema. Dilatación del tronco de la arteria pulmonar, sugerente de hipertensión pulmonar. Derrame pleural bilateral leve. Cardiomegalia. Ateromatosis aortocoronaria. Lesión focal hepática derecha.